TC DE TÓRAX
HALLAZGOS: Examen con adecuada opacificación de la arteria pulmonar y sus ramas, sin identificarse aparición de defectos de llene compatible con trombos. Tronco de la arteria pulmonar de 25 mm de diámetro, sin cambios significativos. Aorta y vasos arteriales supraaórticos permeables y de calibre normal, con ateromatosis, sin variaciones. Corazón de tamaño normal, sin signos de sobrecarga del ventrículo derecho. Ateromatosis coronaria. No se observa derrame pericárdico. Derrame pleural laminar bilateral. Adenopatías prevasculares, paratraqueales inferiores bilaterales, subaórticas y subcarinales de hasta 14 mm. Vía aérea principal permeable. Tubo traqueal con extremo distal a 20 mm de la carina. Bronquiectasias en todos los lóbulos pulmonares, de similar extensión y distribución. Ocupación bilateral difusa del espacio aéreo, con evolución de algunas opacidades de vidrio esmerilado a focos de condensación asociado a engrosamiento septal. El compromiso del parénquima estimado de forma visual persiste de aproximadamente 80%. Persistencia de nódulos cavitados en segmentos basales derechos, el de mayor tamaño evidencia aparición de nivel hidroaéreo. Atelectasia subtotal de los lóbulos inferiores y parcial de los lóbulos superiores. Quiste aéreo de 8 mm en segmento basal medial derecho, sin cambios. No se identifican lesiones óseas de aspecto agresivo. Bocio nodular con algunos nódulos calcificados, sin cambios. Vías venosas centrales de inserción periférica con extremo distal en vena cava superior, sin cambios. Sonda gástrica con extremo distal en el cuerpo, sin cambios.
IMPRESIÓN: Examen sin evidencia de tromboembolismo pulmonar. Extensa neumonía multifocal, con evolución de parte del vidrio esmerilado a condensaciones. Nódulos pulmonares cavitados en lóbulo inferior derecho, uno de estos con aparición de nivel hidroaéreo sugerente con absceso. Atelectasia subtotal de lóbulos inferiores y parcial de lóbulos superiores. Derrame pleural laminar bilateral. Adenopatías mediastínicas. Resto del estudio sin cambios.